DESCRIPCIÓN DE HALLAZGOS:
Se observa un derrame pleural residual a izquierda, loculado. Se ubica en el aspecto lateral del seno costofrénico y asciende hacia posterior. Las hojas pleurales se enriquecen con el contraste y se observan engrosadas a ese nivel. En el extremo superior de esta colección pleural se observa burbujas de gas. En el lóbulo inferior izquierdo se observa condensación del parénquima pulmonar adyacente a la colección pleural. El pulmón derecho no presenta alteraciones. El árbol tráqueo-bronquial principal se observa permeable. Silueta cardíaca discretamente desplazada hacia la derecha. No observo derrame pericárdico. Vena cava izquierda persistente. En el lumen de esta cava izquierda persistente, a la altura de la rama izquierda de la arteria pulmonar se observa pequeño defecto de llene intraluminal, sospechoso de trombo.